Tomografía computada de tórax

Hallazgos:
Vía aérea principal permeable. Compromiso intersticial bilateral, caracterizado por retículo de predominio bibasal y lingular, acompañado de bronquielectasias por tracción, vidrio esmerilado y algunos focos de relleno alveolar en lóbulos superiroes, ya conocidos en examen previo, sin cambios significativos. No se observa panalización. Pequeños nódulos bilaterales, sin cambios. Superficies pulmonares y pericárdicas sin alteraciones. Corazón de tamaño normal. El tronco de la arteria pulmonar mide 32 mm y la aorta ascendente mide 36 mm. Placas calcificadas en pared de arco aortico y aorta descendente. No se observan linfonodos mediastínicos de más de 10 mm. de diámetro menor. Esqueleto torácico sin alteraciones óseas destructivas.

Impresión:
Enfermedad pulmonar intersticial fibrosa sin cambios significativos. Aumento de calibre de arteria pulmonar.